Informe de TC de tórax
Hallazgos: Árbol traqueo bronquial principal permeable. No se demuestra nódulos ni masas pulmonares. La atenuación del parénquima pulmonar no es homogénea, existiendo áreas hipodensas, en relación a tractos lineales algunos de ellos calcificados del parénquima, con aspecto de algún grado de enfisema paracicatricial. También hay un leve enfisema centroacinar que predomina en los lóbulos superiores. Derrame pleural bilateral, sin evidente realce de las hojas pleurales, condensación atelectásica dependiente de los lóbulos inferiores. En mediastino no se observa masas, hay varios linfonodos aumentados de tamaño, de ubicación paratraqueal e inferior, y subcarinal, con diámetros cortos de hasta 11 mm, no confluyentes. Aorta torácica con abundantes calcificaciones, puentes aortocoronarios quirúrgicos. Arteria pulmonar de calibre normal. Corazón globalmente aumentado de tamaño. Secuelas de infarto antero-septo-apical con metaplasia adiposa y algunas calcificaciones. No observo alteraciones del esófago torácico.
Impresión diagnóstica: Sin evidencias de extensión intratorácica de su enfemedad de base. Derrame pleural bilateral, condensación atelectásica asociada. Leve enfisema. Secuelas de infarto al miocardio.